DESCRIPCIÓN DE HALLAZGOS:
Árbol tráqueo-bronquial principal permeable. Grandes vasos mediastínicos de trayecto y calibre normal. Pulmones bien insuflados, sin imágenes de condensación ni nódulos. Fenómenos hipoventilatorios bibasales. No se observa derrame pleural ni neumotórax. No se observa linfonodos mediastínicos aumentados de tamaño. Corazón de tamaño normal. en ventana ósea no se identifican lesiones traumáticas ni destructivas

IMPRESIÓN DIAGNÓSTICA:
Examen sin hallazgos patológicos.